Hallazgos: Árbol traqueo-bronquial principal permeable. No se observan imágenes de condensación. Atelectasia subsegmentaria en la periferia del segmento posterior del lóbulo superior derecho. Nódulo mixto en el segmento superior del lóbulo inferior izquierdo, mide 6 mm. Pequeño nódulo de 4 mm en la periferia del segmento anterior del lóbulo superior derecho, adyacente a la cisura menor. Superficies pleurales y pericardio sin alteraciones. Corazón de tamaño normal. Grandes vasos mediastínicos de trayecto y calibre normales. No se observan linfonodos mediastínicos aumentados de tamaño. Esqueleto torácico sin lesiones traumáticas ni infiltrativas evidentes. Incidentalmente se observa un engrosamiento parietal asimétrico del esófago cervical a nivel C6-C7, parcialmente evaluable, que disminuye el calibre de la columna aérea esofágica a este nivel e impronta la pared posterior de la tráquea, sin un evidente plano de clivaje con esta última, mide aproximadamente 31 mm en el eje céfalo-caudal.
Impresión: Engrosamiento parietal del esófago cervical parcialmente evaluable sin un evidente plano de clivaje con la tráquea, impresiona de aspecto neoplásico. Se sugiere estudio histologico.. Nódulos pulmonares bilaterales, de aspecto indeterminado. Atelectasia subsegmentaria del lóbulo superior derecho.